TC DE TÓRAX

HALLAZGOS:
Artefacto por movimiento respiratorio. Tráquea y bronquios principales permeables. Tubo endotraqueal a 25 mm de la carina. Secreciones en árbol bronquial izquierdo. Atelectasias subsegmentarias en lóbulos inferiores de predominio izquierdo. Nódulo pulmonar sólido de 9 mm en segmento anterior del lóbulo superior izquierdo. Nódulos pulmonares bilaterales calcificados, benignos. Leve derrame pleural bilateral. Corazón aumentado de tamaño. Leve derrame pericárdico. Calcificaciones de arterias coronarias. Tronco de la arteria pulmonar mide 34 mm. Resto de vasos mediastínicos de calibre y trayecto normal. Ateromatosis calcificada de aorta descendente y abdominal. No se observa linfonodos mediastínicos mayores de 10 mm. No se identifica lesiones óseas traumáticas ni de aspecto agresivo. Espondilosis dorsal. Catéter venoso central izquierdo con extremo distal en vena baquiocefálica ipsilateral. Sonda enteral con extremo distal en estómago.

IMPRESIÓN:
Nódulo pulmonar el lóbulo superior izquierdo, de naturaleza indeterminada. Leve derrame pleural bilateral y leve derrame pericárdico. Cardiomegalia. Aumento del diámetro del tronco de la arteria pulmonar. Ateromatosis calcificada de aorta y coronarias.